INFORME DE TC DE TÓRAX

HALLAZGOS:
Árbol traqueobronquial principal permeable, con algunas secreciones y leve engrosamiento bronquial. No se identifica imágenes de condensación. Persisten los nódulos sólidos y con atenuación en vidrio esmerilado bilaterales sin cambios significativos. No han aparecido otros nódulos. Bandas atelectásicas subsegmentarias bibasales. Superficies pleurales y pericardio sin alteraciones. Corazón de tamaño normal. Ateromatosis coronaria. Grandes vasos mediastínicos de calibre y trayecto conservados. Placas ateromatosas calcificadas en aorta torácica y vasos supraaórticos. No se observa linfonodos mediastínicos aumentados de tamaño. Esqueleto torácico sin lesiones agresivas. Quistes renales izquierdos.

IMPRESIÓN:
Nódulos pulmonares sólidos y subsólidos estables. Resto del estudio sin cambios significativos.